Informe de TC de tórax

Hallazgos:
Árbol traqueo-bronquial principal permeable. Atelectasia subsegmentaria basal izquierda. No se observan focos de condensación. Nodulo poligonal en la cisura mayor sugerente de linfonodo intrapulmonar. No se observan nódulos sospechosos. No se observa derrame pleural. Grandes vasos del mediastino de trayecto y calibre conservado. Placas de ateroma en la pared aórtica y arterias coronarias. Corazón de tamaño normal. Pericardio sin lesiones. No se observan linfonodos mediastínicos aumentados de tamaño. Esqueleto torácico sin lesiones traumáticas ni infiltrativas evidentes. Reservorio de quimioterapia en pared toracica anterior derecha con extremo distal de su cateter insinuado en auricula derecha.

Impresión diagnóstica:
Sin evidencias de diseminacion toracica de patologia de base. Ateromatosis aórtica y coronaria